Informe de TC de tórax

Descripción de hallazgos:
Árbol traqueo-bronquial principal permeable. Pulmones sin imágenes de condensación ni nódulos sospechosos. Tenue foco de vidrio esmerilado peribroncovascular en el segmento superior del lóbulo inferior izquierdo (imagen 165), de aproximadamente 22 mm. Superficies pleurales y pericardio sin alteraciones. Corazón de tamaño normal. Grandes vasos mediastínicos de trayecto y calibre normales. Placas de ateroma parcialmente calcificadas en el arco aórtico y aorta descendente, algunas de superficie irregular. Calcificaciones en arterias coronarias. No se observa linfonodos mediastínicos aumentados de tamaño. Esqueleto torácico sin lesiones destructivas ni infiltrativas evidentes. Quiste renal derecho de 8 mm.

Impresión:
Pequeño foco de vidrio esmerilado del lóbulo inferior izquierdo, posiblemente inflamatorio. Ateromatosis aortocoronaria.